Informe de TC de tórax
Hallazgos: Árbol tráqueo bronquial principal permeable. No se observa focos de condensación. Bandas atelectásicas bilaterales, más evidentes en el segmento lingular superior. Nódulo sólido triangular perivascular de 3 mm en el segmento basal lateral del lóbulo inferior izquierdo (imagen 223) con características de linfonodo. No se observa otros nódulos mayores de 3 mm. Superficies pleurales y pericardio sin alteraciones. Corazón de tamaño normal. Grandes vasos mediastínicos de trayecto y calibre normales. Aorta torácica tortuosa, con leve calcificación parietal, sin signos de disección ni hematoma mural. Arteria pulmonar es de calibre normal, no hay evidencia de tromboembolismo central. No se observa linfonodos mediastínicos aumentados de tamaño. Esqueleto óseo sin lesiones destructivas evidentes.
Impresión: Atelectasias subsegmentarias bibasales. Leve calcificación aórtica.